TC DE TÓRAX

DESCRIPCIÓN DE HALLAZGOS:
Árbol traqueo bronquilla principal permeable. Grandes vasos mediastínicos de calibre y trayecto normal. Calcificaciones parietales aórticas. Pulmones adecuadamente insuflados, sin imágenes de condensación. Pequeño nódulo periférico menor de 3 mm en el segmento apicoposterior del lóbulo superior izquierdo, sin cambios con respecto a tomografía del año 2009. Quiste de contenido de 10 mm en el segmento basal posterior del lóbulo inferior derecho, sin cambios respecto a examen previo. No se identifican linfonodos mediastínicos aumentados de tamaño. No se observa derrame pleural ni neumotórax. Corazón de tamaño normal. No se observa derrame pericárdico. Moderada dilatación del esófago. Imagen de burbuja aérea de 3 mm aislada anterior al cayado de la aorta.

IMPRESIÓN DIAGNÓSTICA:
Ateromatosis cálcica aórtica. Moderada dilatación del esófago. Pequeño nódulo pulmonar del lóbulo superior izquierdo de aspecto benigno (estable en tamaño en mas de dos años).